Informe de TC de tórax
Hallazgos: Árbol tráqueo-bronquial principal permeable. Tubo endotraqueal situado a 4,7 cm de la carina. Línea venosa izquierda con extremo distal en VBC Catéter de arteria pulmonar con su extremo distal en rama arterial segmentaria del lóbulo medio. Grandes vasos mediastínicos de trayecto y calibre normal. Adenopatía paratraqueal derecha de 1,6 cm en su diámetro menor con centro hipodenso. Imágenes de condensación bilateral, comprometiendo ambos lóbulos inferiores y parte del lóbulo medio y superior derecho. Condensaciones focales y opacidades en vidrio esmerilado en segmento anterior del LSD y lóbulo medio, asociados a imágenes sugerentes de árbol en brote. Derrame pleural bilateral de escasa cuantía. Corazón de tamaño normal. No se observa derrame pericárdico
Impresión diagnóstica: Neumonía extensa bilateral